Informe de TC de tórax
Descripción de hallazgos: Árbol traqueo-bronquial principal permeable. Traqueocele en el borde postero-lateral derecho del tercio superior de la tráquea. No se observa imágenes de condensación. Pequeños nódulos calcificados pulmonares derechos, benignos. No se observa otros nódulos. Extenso derrame pleural izquierdo, de densidad líquida, sin signos de loculación, que determina atelectasia completa del lóbulo inferior izquierdo, del segmento apicoposterior del lóbulo superior izquierdo y parcial del segmento lingular, además de leve desviación de las estructuras del mediastino hacia la derecha. No se observa nódulos ni engrosamiento pleural a izquierda. No se observa derrame pericárdico. Corazón de tamaño normal. Defecto de llenado central y dilatación para las arterias de los segmentos superior y basal posterior del lóbulo inferior derecho, medial del lóbulo medio y ramas anterior y apical del lóbulo superior derecho, compatibles con trombos. Grandes vasos mediastínicos de trayecto y calibre normales. Ateromatosis cálcica aórtica. Tronco de la arteria pulmonar de calibre normal. No se observan linfonodos mediastínicos aumentados de tamaño. Esqueleto torácico sin lesiones de aspecto agresivo. Reservorio de quimioterapia en región pectoral derecha, con extremo de catéter en vena cava superior.
Impresión diagnóstica: Signos de tromboembolismo pulmonar agudo de las arterias segmentarias derechas, sin signos de sobrecarga ventricular derecha. Extenso derrame pleural izquierdo Ateromatosis cálcica aortica.